Informe de TC de tórax
Antecedentes clínicos: Coartación aórtica operada, aneurisma aorta abdominal operado. Se compara con exámenes previos, último de 2014.
Descripción de hallazgos: By-pass aorto aórtico, desde la aorta ascendente por el lado derecho del corazón hasta la aorta descendente, a nivel de la desembocadura del seno coronario, se encuentra permeable, sin zonas de estenosis. La aorta descendente proximal nativa está muy disminuida de calibre y de pared calcificada, aunque permeable. No se observa flap de disección, hematomas intramurales ni dilataciones aneurismáticas de la aorta torácica. Orígenes de los troncos supraaórticos permeables y de calibre normal. Pequeño aneurisma en el origen de rama intercostal derecha, proximal a la anastomosis aorto-aórtica distal, presente en exámenes previos. No se observa trombos en las ramas principales de la arteria pulmonar, que es de calibre normal. Corazón aumentado de tamaño, por leve dilatación de los ventrículos. El origen de las arterias coronarias es normal, presenta placas de ateroma calcificadas. No se observa derrame pericárdico. No se identifica adenopatías ni derrame pleural. Tiroides aumentada de tamaño, con nódulos bilaterales, los mayores a derecha. Vía aérea principal permeable. No se observa focos de condensación ni nódulos sospechosos. Bandas atelectásicas basales izquierdas. Esqueleto torácico sin lesiones infiltrativas. Alambres de esternotomía continuos.
Impresión: Control de coartación aórtica operada, con by-pass aorto-aórtico permeable. Cardiomegalia. Ateromatosis coronaria. Bocio nodular.